Informe de TC de tórax

Descripción de hallazgos:
Examen técnicamente adecuado, con buena opacificación de la arteria pulmonar y sus ramas. limitado por artefacto de movimiento respiratorio. No se observan defectos de llene en el árbol arterial pulmonar compatibles con trombos. Tronco de la arteria pulmonar de 26 mm de diámetro. Corazón aumentado de tamaño, a expensas de crecimiento de las aurículas, con relación VD/VI menor de 1. Calcificaciones coronarias. Leve derrame pericárdico. Aorta torácica de calibre conservado, con placas de ateroma parietales. Vía aérea principal permeable. No se observa focos de condensación ni derrame pleural. Atelectasias en segmentos basales posteriores. Engrosamiento septal liso difuso asociado a vidrio esmerilado, algo mayor hacia las bases, menos acentuado que en examen previo. Nódulos pulmonares en segmentos posterior de lóbulo superior derecho y lateral del lóbulo medio de hasta 6 mm, sin cambios. No se identifican nódulos sospechosos. Esqueleto torácico sin lesiones destructivas. Secuela de fractura costal izquierda. Pequeña hernia hiatal por deslizamiento.

Impresión diagnóstica:
AngioTc de tórax sin evidencias de tromboembolismo pulmonar. Signos de edema pulmonar, menos acentuado en examen previo. Cardiomegalia. Leve derrame pericárdico. Ateromatosis aortocoronaria. Pequeños nódulos pulmonares estables.